Informe de TC de tórax
Hallazgos: Catéter de quimioterapia con su extremo distal en vena cava superior. Árbol traqueo bronquial principal permeable. No se observa linfonodos mediastínicos aumentados de tamaño. Bandas atelectásicas en los lóbulos inferiores, língula y lóbulo medio. Pequeños nódulos de densidad cálcica de aspecto residual en el segmento lateral del lóbulo medio. Pequeñas lesiones liticas en cuerpos vertebrales, escápulas y esternon.